TC de tórax

Hallazgos:
Tubo traqueal bien posicionados. Arbol traqueo bronquial principal permeable. Derrame pleural bilateral moderado a severo, determinando atelectasia de los segmentos posteriores ambos campos pulmonares. En este contexto se observa una menor disminución de volumen a nivel del lóbulo inferior derecho, el cual se observa condensado y con broncograma aéreo, por lo que podría corresponder a un foco neumónico. Aorta torácica de calibre normal. Arteria pulmonar aumentada de calibre hasta 4 cm a nivel del tronco. Adenopatías vasculares paratraqueales y subcarinales. Sonda enteral por esófago torácico con extremo distal dirigido hacia abdomen. Vía venosa central subclavia derecha con extremo distal en vena cava superior. Corazón levemente aumentado de tamaño. Leve engrosamiento pericárdico.

Impresión:
Foco de condensación del lóbulo inferior derecho compatible con foco neumónico. Derrame pleural bilateral de moderada cuantía. Signos de hipertensión pulmonar.